TC DE TÓRAX
DESCRIPCIÓN DE HALLAZGOS: Árbol traqueo-bronquial principal permeable. Traqueostomía con extremo a 50 mm de la carina, con cuff no insuflado. Condensación-atelectasia subpleural del lóbulo superior derecho, en relación al trayecto del tubo de drenaje pleural retirado, de menor tamaño. Bandas atelectásicas lingular y en el lóbulo inferior derecho. No han aparecido otras opacidades pulmonares. Resolución del derrame pleural derecho. No se observa neumotórax. La colección del mediastino visceral que se controla, ubicada a la altura del arco aórtico, actualmente no se identifica, sólo persiste aumento de la densidad del tejido adiposo del mediastino visceral y posterior, sin observarse colecciones líquidas ni neumomediastino. No se identifican linfonodos mediastínicos aumentados de tamaño. Sonda enteral con extremo distal en bulbo duodenal. Catéter yugular izquierdo con extremo distal insinuado en vena cava superior. Corazón y vasos mediastínicos sin cambios.
IMPRESIÓN: Leves cambios inflamatorios mediastínicos, sin identificarse colecciones ni neumomediastino. Resolución del derrame pleural derecho.